TOMOGRAFÍA COMPUTADA DE TÓRAX

HALLAZGOS:
Examen técnicamente subóptimo, con baja opacificación de la arteria pulmonar y sus ramas. Bajo estas condiciones se identifican: Persisten los defectos de llene central que comprometen la rama arterial pulmonar para el lóbulo inferior izquierdo, extendiéndose hacia las ramas para los segmentos basales del LII y el segmento inferior de la língula, aparentemente con leve mayor obstrucción hacia distal. No se identifican imágenes categóricas de trombos en las ramas de la arteria pulmonar derecha. Mayor extensión de los focos de condensación sugerentes de infarto visualizadas en estudio previo. Opacidad en vidrio derivado del aspecto posterior de los segmentos basales del lóbulo inferior derecho, de reciente aparición, que no presentan morfología en cuña de distribución segmentaria, posiblemente por fenómenos de hipoventilación. Tronco de la arteria pulmonar mide hasta 30 mm. Cámaras cardiacas de tamaño conservado, con relación VD/VI < 1. No se identifica derrame pericárdico. Derrame pleural izquierdo de leve cuantía. Resto del estudio sin cambios significativos con respecto estudio previo.

IMPRESIÓN:
Examen técnicamente subóptimo. Leve mayor extensión del tromboembolismo de aspecto agudo de la rama de la arteria pulmonar para el lóbulo inferior izquierdo, con extensión a los segmentos descritos, sin signos de sobrecarga ventricular derecha. Mayor extensión a los focos de condensación sugerentes de infarto. Opacidad en vidrio esmerilado del aspecto posterior de los segmentos basales del lóbulo inferior derecho, de reciente aparición, que puede estar en el contexto de fenómenos de hipoventilación. Leve derrame pleural izquierdo.